DESCRIPCIÓN DE HALLAZGOS: Árbol traqueo-bronquial principal permeable. No se identifican imágenes de condensación ni nódulos. Superficies pleurales y pericardio sin alteraciones. Corazón de tamaño normal. Aumento del diámetro del tronco de la arteria pulmonar que mide hasta 31 mm. Calibre de la aorta normal. Ateromatosis parcialmente calcificada del arco aórtico y de las arterias coronarias. En particular, no se observa placas calcificadas en la aorta ascendente tubular. No se identifican linfonodos mediastínicos aumentado de tamaño. Esqueleto torácico sin lesiones óseas traumáticas ni destructivas evidentes. La distancia mínima entre el borde posterior del esternón y el corazón es de 11 mm. Leve disminución difusa de la densidad hepática. Cálculo calcificado en el lumen vesicular.
IMPRESIÓN: Ateromatosis aortocoronaria. Aumento del diámetro del tronco de la arteria pulmonar. Colelitiasis. Esteatosis hepática difusa.